Hallazgos: Han desaparecido los focos de condensación periféricos del pulmón izquierdo, persistiendo solo algunas finas imágenes lineales de aspecto cicatricial. No se observan colecciones pleurales. El árbol tráqueo bronquial principal se observa permeable. Vena cava izquierda persistente desembocando en el seno coronario. Corazón discretamente desplazado hacia la derecha. No se observa derrame pericárdico.